Tomografía computada de tórax
Descripción de hallazgos: Arbol tráqueo bronquial principal permeable. Como variante anatómica se observa un bronquio traqueal del LSD. Se logra adecuado contraste a nivel de la aorta sin observar se imágenes sugerentes de disección. La aorta ascendente en su distintos niveles mide: Nivel valvular: 22 mm. Nivel sinusal: 35 mm. Nivel de la unión sinotubular: 28 mm. Aorta ascendente diámetro máximo: 40 mm. Aorta descendente: 21 mm. Arteria pulmonar de calibre normal. No se observan defectos de llene en su trayecto. Relación VD/VI menor a 1. Pulmones adecuadamente insuflados sin imágenes de condensación. Se observan nódulos pulmonares a nivel de: segmento superior del LID de 5 mm. segmento basal anterior LID, de 5 mm. Lóbulo medio de 3 mm, con márgenes poligonales. No se observan adenopatías mediastínicas aumentadas de tamaño. No se observa derrame pleural ni neumotórax. Silueta cardíaca de tamaño normal.
Impresión: Examen negativo para disección aórtica. Aorta ascendente levemente dilatada. Nódulos pulmonares de naturaleza indeterminada.